TOMOGRAFÍA COMPUTADA DE TÓRAX
HALLAZGOS: Se obtuvo buena representación del tronco y las ramas de la arteria pulmonar. No se observan defectos de llenado sugerentes de trombos. Calibre del tronco de la arteria pulmonar alcanza 2,8 cm. La relación entre el diámetro del ventrículo derecho y el ventrículo izquierdo es menor a 1. No se observa derrame pericárdico. No se observan cambios significativos con respecto a foco de condensación lóbulo inferior izquierdo y derrame pleural derecho. Ha aparecido una colección extrapleural en la pared posterior de la base del hemitorax derecho, sitio donde se ubicaba catéter pigtail, de 50UH de densidad que mide 6,5 x 9 x 3,5 cm, con el aspecto de hematoma. El calibre de las arterias bronquiales se encuentra dentro de lo normal. Tubo oro-traqueal con extremo distal a nivel de la carina.
IMPRESIÓN: Examen negativo para TEP. Colección de aspecto hemática en pared posterior de hemitórax derecho. Resto de examen sin cambios significativos con respecto a examen previo.